TC de tórax

Hallazgos:
Signos de trombosis crónica que compromete las venas axilar, subclavia, yugular y vena braquiocefálica derechas, asociado a marcado desarrollo de colaterales tortuosas en región axilar derecha, cervical bilateral, en mediastino y pared torácica. Signos de trombosis crónica y parcial de la vena cava superior. En el extremo distal de la vena subclavia derecha se identifican los restos de un catéter con lumen trombosado, que se extiende en forma continua hasta la vena cava superior. Adosado a la pared del extremo distal de la vena cava superior e insinuándose hacia la aurícula derecha, existe además otra pequeña imagen densa - hipodensa, que puede corresponder a un fragmento discontinuo del extremo distal del catéter, con un trombo adherido. No se logra adecuada representación de la vena subclavia izquierda en su trayecto más distal cercano a la confluencia con la vena yugular, lo que puede estar determinado también por trombosis crónica. Permeabilidad de la vena yugular izquierda y del trayecto hasta la confluencia de la innominada con la vena cava inferior. En relación al trayecto entre extremo distal de la vena subclavia izquierda y la confluencia de la innominada con la vena cava inferior, se identifica una imagen lineal en la periférica de la pared vascular, hiperdensa y discontinua, que puede corresponder a calcificación periférica de un trombo antiguo o menos probablemente a restos de un catéter discontinuo, hallazgos a correlacionar con antecedentes. Aorta torácica permeable y de calibre conservado. Origen permeable de los troncos supraaórticos, tronco celíaco y de la arteria mesentérica superior. Tronco de la arteria pulmonar de calibre normal. Corazón aumentado de tamaño, con leve crecimiento de cavidades derechas. Numerosos linfonodos axilares, cervicales inferiores, supraclaviculares, mediastínicos paratraqueales superiores e inferiores, prevasculares, subcarinales e hilares, algunos aumentados de tamaño hasta 14 mm. Tráquea y bronquios fuentes permeables. Extensas opacidades difusas en vidrio esmerilado bilateral y engrosamiento septal liso. Opacidades en banda y atelectasias en ambos lóbulos inferiores. Nódulos calcificados en ambos ápices pulmonares, cicatriciales. Bandas parenquimatosas, con calcificaciones también en ambos lóbulos superiores y lóbulo medio, de aspecto cicatricial. Derrame pleural bilateral, mayor a derecha, siendo al menos moderado. Esqueleto torácico sin lesiones agresivas evidentes.

Impresión diagnóstica:
Trombosis venosa crónica de las venas yugular interna, subclavia, axilar y braquiocefálica a derecha. Asocia desarrollo de abundantes colaterales mediastínicas, cervicales, axilares y de la pared torácica. Trombosis venosa crónica parcial de la vena cava superior y posiblemente de la vena subclavia izquierda. Resto de catéter vascular en trayecto subclavio - vena cava superior. Existe un pequeño fragmento distal y discontinuo, que se insinúa hacia la aurícula derecha, esto último sugerente de un pequeño fragmento discontinuo del catéter con un trombo adherido. Imagen lineal densa periférica en relación a los vasos venosos izquierdos e innominada, que puede corresponder a calcificación de un trombo antiguo o al marcador de restos de un segundo catéter. Hallazgo que debe ser correlacionado con antecedentes. Adenopatías cervicales, supraclaviculares, axilares, mediastínicas e hiliares Signos de congestión pulmonar. Cardiomegalia. Nódulos pulmonares y bandas parenquimatosas parcialmente calcificados, de aspecto cicatricial.